INFORME DE TC DE TÓRAX
DESCRIPCIÓN DE HALLAZGOS: Vía aérea principal permeable. Engrosamiento bronquial leve. Pulmones con múltiples opacidades en vidrio esmerilado y, en menor medida, focos de condensación en todos los lóbulos, predominantemente en los inferiores, evidenciando distribución preferentemente periférica. No se observan nódulos sospechosos. No se identifica derrame pleural. Corazón de tamaño normal, sin derrame pericárdico. Leve dilatación del tronco de la arteria pulmonar, mide 32 mm de diámetro. Restantes grandes vasos mediastínicos de calibre normal. Adenopatía hiliar derecha de 11 mm. Esqueleto torácico sin lesiones traumáticas ni destructivas.
IMPRESIÓN: Neumonía multifocal con patrón altamente sugerente de COVID-19. Adenopatía hiliar derecha, posiblemente reactiva. Leve dilatación del tronco de la arteria pulmonar.